TC de tórax

Descripción de hallazgos:
Árbol tráqueo-bronquial principal permeable. Grandes vasos mediastínicos de trayecto y calibre normal. Ateromatosis cálcica de aorta y vasos principales. Aorta ascendente de 29mm, descendente de 24mm y tronco de arteria pulmonar de 25mm de diámetro. Pulmones bien insuflados, sin imágenes de condensación ni nódulos. Fibrosis periosteofito segmento posterior LID. No se observa derrame pleural. Espondilosis dorsal. No se observa linfonodos mediastínicos aumentados de tamaño. Corazón de tamaño normal.

Impresión diagnóstica:
Examen sin hallazgos sugerentes de diseminación secundaria en el tórax. Ateromatosis aórtica y de vasos principales.